TC de tórax
Descripción de hallazgos: Se logra adecuada opacificación de la arteria pulmonar. No se observan defectos de llene endoluminales sugerentes de trombos. El árbol traqueobronquial se observa permeable, sin defectos endoluminales ni áreas estenóticas evidentes. Pulmones moderadamente insuflados, con múltiples opacidades nodulares en “vidrio esmerilado” en todos los campos pulmonares, que impresionan ser predominante en los segmentos superiores. No se observa aumento de grosor de los septos interlobulillares. Vasos mediastínicos de configuración habitual,. Linfonodos mediastínicos paratraqueales, aortopulmonares y paracardiacos derechos aumentados de tamaño. No hay evidencias de derrame pericárdico . No hay signos de neumotórax. Derrame pleural a derecha, de leve cuantía, con engrosamiento y realce de las hojas pleurales.Tambien se observa imágenes que sugieren loculación. La relación entre ventrículo derecho y ventrículo izquierdo menor a 1. La arteria pulmonar es de calibre normal a nivel de su tronco principal.
Impresión: Examen negativo para tromboembolismo pulmonar. Enfermedad pulmonar difusa, sin atributos de especificidad. Correlacionar con antecedentes clínicos y evolución. Derrame pleural a derecha con características de exudado. Adenopatías mediastínicas.